Informe de TC de tórax
Hallazgos: Examen técnicamente adecuado, con buena opacificación de la arteria pulmonar y sus ramas. No se observan defectos de llene en el árbol arterial pulmonar compatibles con trombos. Tronco de la arteria pulmonar de 24 mm de diámetro. Cámaras cardiacas de tamaño conservado, con relación VD/VI < 1. Grandes vasos mediastínicos sin alteraciones. No se observan linfonodos mediastínicos aumentados de tamaño. Superficies pleurales y pericardio sin alteraciones. Árbol traquebronquial principal permeable. Atelectasia casi completa del LID. Sin imágenes de condensación ni nódulos. Derrame pleural bilateral leve de predominio derecho. Esqueleto torácico sin lesiones destructivas. Disminución de altura de la plataforma superior de cuerpos vertebrales desde T7 a T10. Fracturas costales izquierdas consolidadas.
Impresión diagnóstica: Examen sin evidencias de tromboembolismo pulmonar. Atelectasia parcial del LID. Derrame pleural bilateral leve, mayor a derecha.